TC DE TÓRAX
DESCRIPCIÓN DE HALLAZGOS: En el campo pulmonar derecho en relación a la cisura mayor se observa una estructura vascular venosa de 15 mm de calibre que drena a la vena cava inferior, algunos milímetros craneal a la confluencia de las venas hepáticas. No se identifica vena pulmonar superior derecha. Las venas pulmonares inferiores se observan de aspecto habitual. El tronco de la arteria pulmonar mide 38 mm, observándose dilatación de los vasos arteriales pulmonares de predominio central. La aorta ascendente mide 21 mm y la descendente 19 mm. Moderada dilatación de cavidades cardíacas derechas, destacando aurícula y izquierda de pequeño tamaño y compresión del ventrículo izquierdo. Se observa derrame pericárdico de leve cuantía. No se observan masas ni adenopatías mediastínicas. Tráquea y bronquios principales permeables con variante en la bifurcación bronquial a derecha. No se observa derrame pleural. Múltiples opacidades pequeñas , centrales y periféricas en ambos pulmones, con densidad en vidrio esmerilado. Las mamilas se observan asimétricas, impresionando existir tejido mamario retroareolar a derecha, lo que podría estar en el contexto de ginecomastia.
IMPRESIÓN: Drenaje venoso anómalo superior derecho. Hipertensión arterial pulmonar y signos de sobrecarga ventricular derecha. Múltiples opacidades pulmonares parchadas bilaterales, compatibles con cuadro infeccioso. Leve derrame pericardico.